TC de tórax
Hallazgos: En el territorio vascular pulmonar no se observan defectos de llene que sugieran tromboembolismo. El tronco de la arteria pulmonar principal mide 24 mm. Corazón de tamaño normal. La relación ventrículo derecho-ventrículo izquierdo es menor de 1. Aorta torácica de calibre conservado. Arterio-esclerosis aórtica. Linfonodos hiliares levemente aumentados de tamaño. Tráquea y bronquios permeables, de calibre conservado. No se observan focos de condensación ni nódulos mayores de 3 mm. Leve derrame pleural derecho. Ascenso gástrico retroesternal sin alteraciones.
Impresión: Examen negativo para tromboembolismo pulmonar. Leve derrame pleural derecho.